DESCRIPCIÓN DE HALLAZGOS:
Examen técnicamente adecuado, con buena opacificación de la arteria pulmonar y sus ramas. No se observan defectos de llene en el árbol arterial pulmonar compatibles con trombos. Tronco de la arteria pulmonar de 27 mm de diámetro. Corazón de tamaño normal. Leve derrame pericárdico. Grandes vasos mediastínicos sin alteraciones. Adenopatías mediastínicas bilaterales de mayor tamaño en el grupo paratraqueal derecho donde alcanzan los 31 mm de diámetro mayor, paraaórtico izquierdo de 25 mm, sobre aórtico izquierdo de 18 mm, en ambos hilios de de 47 mm a derecha y 39 mm a izquierda, formando masas confluentes por donde atraviesan las estructuras vasculares sin provocar estenosis ni amputandolas. Múltiples nodulillos centrolobulillares bilaterales de predominio posterior, , asociado algunos de mayor tamaño, mayor de ellas de 24 mm en el segmento basal posterior del lóbulo inferior derecho. Árbol traqueo-bronquial principal permeable. Esqueleto torácico sin lesiones.

IMPRESIÓN DIAGNÓSTICA:
Examen sin evidencias de tromboembolismo pulmonar. Múltiples nódulos y nodulillos pulmonares compatible con implante secundario. Adenopatías mediastínicas bilaterales, que forman masas adenopáticas confluentes. Leve derrame pericárdico.